Informe de TC de tórax

Hallazgos:
Tráquea y bronquios principales permeables. Pulmones adecuadamente insuflados. No se observa focos de consolidación. Nódulo subsólido de 3 mm en el segmento medial del lóbulo medio (Imagen 189), con características de linfonodo. Nódulo calcificado de 4 mm en el segmento basal lateral del LII (Imagen 217). Tenues atelectasias subsegmentarias bibasales y en lóbulo medio. Superficie pleural y pericárdica sin alteraciones. Corazón de tamaño normal. Grandes vasos mediastínicos de trayecto y calibre normales. Ateromatosis aortica y de vasos supraaórticos. No se identifican linfonodos mediastínicos e hiliares mayores de 10 mm. Mínima espondilosis dorsal. Exostosis de la apófisis lateral derecha de T9, que articula con el cuello de la costilla ipsilateral y se acompaña de cambios degenerativos. Fusión incompleta de los elementos posteriores de la vertebra T12. Hernia hiatal por deslizamiento.

Impresión:
Exostosis de la apófisis lateral derecha de T9 de aspecto no agresivo. Articula con la costilla ipsilateral y se acompaña de cambios degenerativos. Nódulos pulmonares, de aspecto benignos. Hernia hiatal.